Hallazgos:
Pulmones adecuadamente insuflados. No se observan focos de condensación ni nódulos pulmonares de aspecto sospechoso. No se identifica derrame pleural. Pequeña calcificación en el tejido adiposo extrapleural basal derecho, inespecífica. Grandes vasos mediastínicos de calibre normal. Placas de ateroma parcialmente calcificadas parietales aórticas. Corazón de tamaño normal. No se identifican derrame pericárdico. No se identifican linfonodos mediastínicos aumentado de tamaño. No se observa lesiones óseas de aspecto agresivo. Hernia hiatal por deslizamiento. Lesión sólida cortical renal izquierda de 12 mm. Quistes renales de aspecto simple bilaterales. Calcificación en la región vesicular. Nódulo sólido suprarrenal derecho de 12 mm. Divertículos no complicados en los segmentos visibles del colon.

Impresión:
Estudio sin evidencia de diseminación torácica. Hernia hiatal. Lesión sólida renal izquierda, de naturaleza indeterminada. Ateromatosis aórtica.